TOMOGRAFÍA COMPUTADA DE TÓRAX

ANTECEDENTES:
Estenosis valvular aórtica.

HALLAZGOS:
Aorta torácica y arteria pulmonar de calibre conservado. La aorta ascendente mide 37 mm de la descendente 24 mm. Calcificaciones en la válvula aórtica. Placas de calcio en el cayado y algunas en la aorta descendente. En la región tubular de la aorta se observa una calcificación aislada posteromedial superior. Calcificaciones en arterias coronarias. Calcificación en el anillo de la válvula mitral. Corazón aumentado de tamaño a expensas de las cavidades izquierdas. Hernia hiatal por deslizamiento. Tráquea y bronquios permeables. No se observan focos de condensación ni nódulos sospechosos. Bandas atelectásicas subsegmentarias basales. No se observa derrame pleural.

IMPRESIÓN:
Valvulopatía aórtica. Aterosclerosis aórtica según lo descrito. Aterosclerosis coronaria. Hernia hiatal.